Informe de TC de tórax

Descripción de hallazgos:
Árbol traqueo-bronquial principal permeable. Pulmones sin imágenes de condensación ni nódulos sospechosos. Opacidad de aspecto atelectásico basal posterior bilateral. Derrame pleural marginal bilateral. Corazón de tamaño normal. Pericardio sin alteraciones. Grandes vasos mediastínicos de trayecto y calibre normales. Como variante anatómica la arteria carótida izquierda tiene su origen en la arteria braquiocefálica derecha. No se observan linfonodos mediastínicos aumentados de tamaño. Esqueleto torácico sin lesiones traumáticas ni infiltrativas evidentes. Signos de anquilosis ósea costal y calcificación del ligamento vertebral anterior.

Impresión diagnóstica:
Banda atelectásica basales y derrame pleural marginal bilateral.